Tomografía computada de tórax

Hallazgos:
Examen técnicamente adecuado, con buena opacificación de la arteria pulmonar y sus ramas. Defecto de llene en banda en la arteria interlobar derecha, compatible con trombo. Se asocia a oclusión total de la rama segmentaria del segmento superior del LID. Tronco de la arteria pulmonar de 21 mm de diámetro, valor en rango normal. Relación VD/VI menor a 1. Grandes vasos mediastínicos de trayecto y calibre normal. Árbol tráqueo-bronquial principal permeable. Condensación pulmonar triangular de base pleural en el segmento superior del LID, que puede corresponder a infarto pulmonar. Superficies pleurales y pericardio sin alteraciones. Linfonodos mediastínicos de tamaño normal. Corazón de tamaño normal. Múltiples callos de consolidación ósea en arcos costales y esternón, compatibles con fracturas antiguas.

Impresión:
Trombo residual en arteria interlobar derecha y rama segmentaria del segmento superior del LID asociado a condensación pulmonar derecha compatible con infarto pulmonar.